HALLAZGOS:
Se obtiene contraste adecuado de la arteria pulmonar y sus ramas. No se observa defectos sugerentes de trombos. Cámaras cardíacas de tamaño normal. Relación ventrículo-ventrículo izquierdo menor a 1. No se observa derrame pericárdico. En ambos pulmones se observa numerosas densidades centro-lobulillares, algunas con configuración en árbol en brote. Se asocian a pequeños focos de condensación lobulillar. No se observa derrame pleural. Arbol tráqueo bronquial principal permeable. Tubo endotraqueal en posición adecuada. Ateromatosis cálcica aórtica. Línea venosa en vena cava superior.

IMPRESIÓN DIAGNÓSTICA:
Examen negativo para tromboembolismo pulmonar. Las alteraciones pulmonares son sugerentes de un cuadro inflamatorio/infeccioso multifocal.